Tomografía computada de tórax
Descripción de hallazgos: Árbol tráqueo-bronquial principal permeable. Disminución de volumen, bandas parenquimatosas y bronquiectasias de lóbulos superiores, posiblemente secuelares. Grandes vasos mediastínicos de trayecto y calibre normales. Escasas calcificaciones parietales aórticas. Pulmones bien insuflados, sin imágenes de condensación. Nódulos menores a 5 mm en segmentos lateral del lóbulo medio y posterior de lóbulo inferior derecho. No se observa derrame pleural. Escasos linfonodos mediastínicos, menores a 10 mm. Corazón de tamaño normal. Calcificación leve de válvula aòrtica.
Impresión: Nódulos pulmonares de naturaleza indeterminada. Cambios secuelares en ambos lóbulos superiores..